Hallazgos:
Artefacto por movimiento respiratorio y cardíaco, que degrada la calidad del estudio. Vía aérea principal permeable. Pequeño traqueocele posterolateral derecho. No se observa focos de condensación ni nódulos pulmonares sospechosos. No se observa derrame pleural. Grandes vasos mediastínicos de calibre normal. Mínima dilatación de arterias bronquiales, que nacen del arco aórtico y se dirigen al hilio pulmonar derecho. Corazón de tamaño normal. No se observa derrame pericárdico. Linfonodos mediastínicos de tamaño normal. Pequeña imagen quística bien delimitada en la región cervical inferior, de 7 mm, ubicada detrás del lóbulo tiroideo derecho y adyacente al esófago, inespecífica. Pequeña hernia hiatal por deslizamiento. Esqueleto torácico sin lesiones traumáticas ni destructivas.

Impresión:
Pequeña hernia hiatal por deslizamiento.